HALLAZGOS:
Árbol traqueo-bronquial principal permeable, con engrosamiento de las paredes bronquiales. Focos de vidrio esmerilado en ambos lóbulos superiores, lóbulo medio y lóbulo inferior izquierdo en donde tienden a ser más confluentes a nivel del segmento basal posterior. Leve enfisema centrolobulillar principalmente en lóbulos superiores y algunas imágenes quísticas de hasta 10 mm lóbulos inferiores. Nódulo calcificado de 3 mm en el segmento superior del lóbulo inferior derecho. Superficies pleurales y pericardio sin alteraciones. Corazón de tamaño normal. Grandes vasos mediastínicos de calibre normal. No se observan linfonodos mediastínicos aumentados de tamaño.

IMPRESIÓN DIAGNÓSTICA:
Múltiples focos de vidrio esmerilado en ambos pulmones, con tendencia a confluir en el segmento basal posterior del lóbulo inferior izquierdo, de probable origen inflamatorio - Infeccioso. Leve enfisema pulmonar.